Informe de TC de tórax

Hallazgos:
La arteria pulmonar y sus ramas presentan adecuada opacificación tras la administración de medio de contraste. Se identifica defectos de llenado endoluminales en el origen de la arteria para el segmento anterior del lóbulo superior derecho y en la arteria para el lóbulo inferior izquierdo. El tronco de la arteria pulmonar mide 26 mm de diámetro. La relación ventrículo derecho - izquierdo es menor a 1. Aorta y ramas principales permeables. No se observan linfonodos mediastínicos mayores de 10 mm de diámetro. Corazón de tamaño conservado. No se identifica derrame pericárdico. No se identifica focos de condensación ni derrame pleural. Nódulo en vidrio esmerilado que mide 6 mm de diámetro ubicado en segmento medial del lóbulo medio.

Impresión:
Tromboembolismo pulmonar de bajo grado en arteria para el segmento anterior del lóbulo superior derecho y arteria para el lóbulo inferior izquierdo, sin signos de infarto. Nódulo en segmento medial del lóbulo medio.